Informe de TC de tórax
Hallazgos: Árbol traqueo-bronquial principal permeable. No se observan focos de condensación. Atelectasia basal derecha. Nódulo de 4 mm en el lóbulo medio (imagen 156). Superficies pleurales y el pericardio sin alteraciones. Corazón de tamaño normal. Grandes vasos mediastínicos de trayecto y calibre normales. No se observa linfonodos mediastínicos aumentados de tamaño. Algunas placas calcificadas y no calcificadas en la raíz aórtica y aorta descendente. Esqueleto torácico sin lesiones traumáticas ni destructivas. Incidentalmente se observa masa mal definida hipodensa a nivel del hilio hepático, que determina dilatación de la vía biliar intra y extra hepática. Colelitiasis. Nódulo subcutáneo ovalado de 16 mm, densidad quística (18 UH), ubicado sobre el manubrio esternal.
Impresión: Nódulo pulmonar derecho de naturaleza indeterminada. Nódulo subcutáneo de la pared torácica.